Informe de TC de tórax

Antecedentes:
Neumonía en paciente inmunocomprometido.

Hallazgos:
Tráquea y bronquios permeables. Se observa patrón micronodular bilateral difuso algo más acentuado en las regiones medias y superiores que en algunos cortes impresiona comprometer las cisuras. Se asocia a aumento atenuación en vidrio esmerilado, opacidades lineales y escasos focos de relleno alveolar en las bases. También se visualizan algunas opacidades peribronquiales mal delimitadas. Superficies pleurales normales. Aorta torácica y arteria pulmonar de calibre conservado. Corazón tamaño normal de la densidad sanguínea que sugiere algún grado de anemia. No se observan linfonodos hiliares o mediastínicos aumentados de tamaño. Estructura ósea sin lesiones. Esplenomegalia.

Impresión:
Patrón micronodular bilateral difuso, vidrio esmerilado y escasos focos de relleno alveolar, con respecto de un compromiso infeccioso. Plantea el diagnóstico diferencial entre germen oportunista y una TBC.